TC de tórax
Descripción de hallazgos: Árbol traqueo-bronquial principal permeable. Marcada disminución de opacidades en vidrio esmerilado y remisión de focos de condensación descritos en examen previo persistiendo algunas opacidades bilaterales lineales, reticulares y en vidrio esmerilado de distribución parcheada, de predominio hacia los lóbulos inferiores. El lóbulo inferior izquierdo y la língula muestran opacidades en vidrio esmerilado de distribución centrolobulillar, algo confluentes. No se observa nódulos pulmonares sospechosos. Superficies pleurales sin alteraciones. No se observa derrame pleural. Pericardio sin alteraciones. Corazón de tamaño normal. Grandes vasos mediastínicos de trayecto y calibre conservados. El tronco de la arteria pulmonar mide 24 mm y la aorta ascendente mide 30 mm. No se observa linfonodos mediastínicos aumentados de tamaño. No se identifican lesiones óseas traumáticas ni infiltrativas. Disminución difusa de la densidad hepática, compatible con esteatosis.
Impresión: Enfermedad pulmonar difusa, posiblemente en contexto de mesenquimopatía, con marcada disminución de las opacidades en vidrio esmerilado y remisión de los focos de condensación. El vidrio esmerilado de língula y lóbulo inferior izquierdo puede ser de origen inflamatorio - infeccioso.